Informe de TC de tórax

Hallazgos:
Vía aérea principal permeable. No se observa focos de condensación. Pequeño nódulo sólido de 3 mm en el segmento superior del lóbulo inferior izquierdo (imagen 47, serie 5), sin cambios. No se observa derrame pleural. Grandes vasos mediastínicos de calibre conservado, permeables. Corazón de tamaño normal. No se observa derrame pericárdico. No se observa adenopatías. Esqueleto torácico sin lesiones infiltrativas.

Impresión diagnóstica:
Pequeño nódulo del lóbulo inferior izquierdo, de naturaleza indeterminada, estable.